TOMOGRAFÍA COMPUTADA DE TÓRAX
DESCRIPCIÓN DE HALLAZGOS: Árbol traqueo-bronquial principal permeable. No se observa focos de condensación ni nódulos pulmonares de carácter sospechoso. Pequeñas cicatrices parenquimatosas en el lóbulo superior derecho. Superficies pleurales y pericárdica sin alteraciones. Corazón de tamaño normal. Aorta torácica trayecto y calibre conservado. Arteria pulmonar levemente aumentada de calibre, mide 31 mm. Parece existir un nacimiento anómalo coronario dado que el nacimiento del tronco izquierdo y la CD se observan en íntima contigüidad, lo que no es habitual. No se observa linfonodos mediastínicos aumentado de tamaño. Esqueleto torácico sin lesiones traumáticas ni infiltrativas evidentes.
IMPRESIÓN DIAGNÓSTICA: Examen sin evidencias de hiperplasia tímica o timoma